Hallazgos:
Levocardia con levoapex. Situs solitus bronquial, atrial y abdominal. Conexiones auriculoventriculares y ventriculoarteriales concordantes. Conexiones venosas sistémicas y pulmonares normales. Ducto arterioso permeable levemente cónico tipo A de Krichenko de 7 mm de longitud. El extremo aortico mide 8 x 4 mm y el extremo pulmonar 4 x 2 mm El tronco de la arteria pulmonar mide 32 x 29 mm y sobrepasa el diámetro de la aorta ascendente al mismo nivel. Las dimensiones de la aorta son las siguientes: Medidas (mm) Anillo valvular 23 Porcion sinusal 31 Union sinotubular 24 Aorta ascendente 25 Cayado aortico 21 Istmo 20 Aorta descendente 20 Cámaras cardíacas de tamaño normal. Pericardio normal. Superficies pleurales normales.

Impresión diagnóstica:
· Situs solitus bronquial, atrial y abdominal. · Ducto arterioso permeable tipo A de Krichenko. · Aumento de diámetro de la arteria pulmonar